Tomografía computada de tórax

Descripción de hallazgos:
Árbol tráqueo-bronquial principal permeable. Ha aparecido un nódulo sólido en el segmento apical del lóbulo superior derecho de 7 mm de diámetro (imagen 43). El nódulo en el segmento basal-lateral del lóbulo inferior derecho, mide 18 mm y no se observa cavitación como en estudio previo (imagen 90), medía 17 mm. El nódulo del segmento basal lateral del lóbulo inferior izquierdo ha aumentado de tamaño, actualmente mide 31 mm y anteriormente medía 25 mm (imagen 85). No se identifica imágenes de condensación. Suturas quirúrgicas en ambos campos pulmonares. Superficies pleurales y pericardio sin alteraciones. Corazón de tamaño normal. Grandes vasos mediastínicos de trayecto y calibre conservados. Linfonodo subaórtico de 10 mm (medía 9 mm). No se observa otros linfonodos aumentados de tamaño. Reservorio de quimioterapia subcutáneo supraclavicular derecho con extremo distal insinuado en aurícula derecha. Esqueleto torácico óseo sin lesiones traumáticas ni destructivas evidentes.

Impresión:
Nódulo en lóbulo superior derecho de reciente aparición y crecimiento de los nódulos de los lóbulos inferiores, compatibles con implantes secundarios. Adenopatía mediastínica subaórtica.